Tomografía computada de tórax

Descripción de hallazgos:
Tráquea y bronquios fuentes pemeables. Tubo traqueal con extremo distal a 25 mm de la carina. Leve engrosamiento del intersticio axial bilateral. Foco de condensación y atelectasia que compromete los segmentos basales posterior y lateral del lóbulo inferior izquierdo. Opacidades en vidrio esmerilado en los segmentos apical y posterior del lóbulo superior y en el lóbulo inferior a derecha. Fenómenos atelectásicos pulmonares derechos. Neumotórax laminar derecho y leve a izquierda. Derrame pleural laminar bilateral. Tubos de drenaje pleura, bilaterales con extremos en las regiones posteriores. Grandes vasos mediastínicos de calibre conservado. Corazón de tamaño normal. Extensas calcificaciones coronarias. Signos de revascularización miocárdica. Catéter yugular izquierdo con extremo en la confluencia yugulosubclavia izquierda y catéter central derecho con extremo en tronco venoso braquiocefálico derecho. Sonda enteral avanzada a abdomen. Hernia hiatal por deslizamiento. Extenso enfisema de partes blandas cervical izquierdo y en pared torácica bilateral, mayor a izquierda, así como en la región preesternal, asociado a aumento de densidad del tejido adiposo. Alambres de cerclaje esternal continuos. Electrodos epicárdicos. Aumento difuso de la densidad del esqueleto torácico, que pudiera estar en contexto de nefropatía crónica.

Impresión:
Condensación y atelectasia basal izquierda. Opacidades en vidrio esmerilado pulmonares derechas que pudieran ser de origen inflamatorio. Derrame pleural laminar y neumotórax bilateral. Ateromatosis coronaria y signos de revascularización miocárdica. Extenso enfisema de partes blandas cervical y de pared torácica. Hernia hiatal por deslizamiento.